TC de tórax
Hallazgos: Se realiza adquisiciones en fase angiográfica, en la cual se observa la aorta de calibre normal, permeable y sin imágenes de disección. Se logra opacificación adecuada de la arteria pulmonar, en distintas fases, la cual es de calibre normal a nivel del tronco principal, no se observan imágenes endoluminales sugerentes de trombo. El árbol traqueobronquial permeable. Pulmones regularmente insuflados. No se observan focos de condensación neumónica. Algunas atelectasias basales a izquierda con ocupación parcial del seno costofrénico ipsilateral, por tejido de aspecto cicatricial. Se observan además algunas placas pleurales parcialmente calcificadas hacia el aspecto posterior y en la superficie diafragmatica. No hay evidencias de derrame pleural ni neumotórax. En situación paravertebral izquierda alta, se identifica una pequeña imagen nodular con densidad de partes blandas homogénea que mide aproximadamente 15 mm (no visible en tomografia computada previa del 7.09.08) Vasos mediastínicos principales de configuración habitual. No se observa linfonodos mediastínicos aumentados de tamaño. Corazón de tamaño normal, sin evidencias de derrame pericárdico.
Impresión: Examen negativo para tromboembolismo pulmonar. No hay evidencias de disección aórtica en esta exploración. Los cambios descritos en la base pulmonar izquierda impresionan de origen secuelar. Nódulo de 15 mm paravertebral izquierdo superior, posiblemente de origen neural.